HALLAZGOS: Árbol traqueo-bronquial principal permeable. Tubo endotraqueal de implantación baja, con extremo distal insinuado en bronquio fuente derecho. Atelectasia subsegmentaria basales bilaterales. Múltiples focos de relleno alveolar bilaterales, que comprometen el segmento posterior del lóbulo superior derecho, el segmento apicoposterior de lóbulo superior izquierdo y predominantemente hacia los segmentos basales de ambos lóbulos inferiores, mayor a izquierda. No se observan nódulos mayores a 5 mm. No se observa derrame pleural ni pericárdico. Corazón de tamaño normal. Grandes vasos mediastínicos de trayecto y calibre normales. No se observan linfonodos mediastínicos aumentados de tamaño. Esqueleto torácico sin lesiones. Lesiones focales hepáticas hipodensas, en los segmentos II-III, en relación al domo hepático en el mayor tamaño mide 21 mm.
IMPRESIÓN: Múltiples focos de relleno alveolar bilaterales, dado su distribución, impresionan ser compatibles con diagnóstico de referencia. Tubo endotraqueal de implantación baja, con extremo distal insinuado en bronquio fuente derecho. Atelectasias subsegmentarias bibasales. Lesiones focales hepáticas, de aspecto inespecífico. Conversado con médico tratante.